Informe de TC de tórax

Hallazgos:
Vía aérea principal permeable. Bronquiectasias quísticas y cilíndricas centrales aisladas en el lóbulo medio, que se encuentra levemente disminuido de volumen. No se observa focos de condensación ni nódulos pulmonares. Tampoco derrame pleural. Grandes vasos mediastínicos permeables y de calibre conservado. Arteria vertebral izquierda desde el arco aórtico, como variante anatómica. Corazón de tamaño normal, no se observa derrame pericárdico. Sin lesiones óseas de carácter agresivo. Cambios degenerativos glenohumerales derechos.

Impresión:
Bronquiectasias y atelectasia parcial del lóbulo medio.